Antecedentes clínicos:
Sospecha de neumonía y fractura costal. No se cuenta con tomografías previas.

Descripción de hallazgos:
Artefacto por movimiento respiratorio y adquisición en espiración. Árbol traqueobronquial principal permeable, con secreciones en el bronquio fuente derecho. Engrosamiento difuso de las paredes bronquiales. Algunas bronquiectasias cilíndricas principalmente basales. Opacidades reticulares y en vidrio esmerilado pulmonares bilaterales de distribución parcheada, asociadas a bronquiectasias y bronquiolectasias por tracción, sin panalización. Vidrio esmerilado difuso en los lóbulos superiores. Leve enfisema paraseptal y centroacinar. No se identifica nódulos de carácter sospechoso. Atelectasia del segmento basal posterior del lóbulo inferior izquierdo. Leve derrame pleural izquierdo. Grandes vasos mediastínicos de calibre conservado. Calcificaciones parietales aórticas. Corazón de tamaño conservado. Extensas calcificaciones en arterias coronarias. No se observa derrame pericárdico. No se identifica adenopatías. Dilatación y contenido de retención en el esófago torácico en el segmento medio. Catéter yugular izquierdo con extremo distal en vena braquiocefálica izquierda. Fractura del 2º al 10º arco costales anteriores izquierdos, con algunos signos de consolidación en evolución y sin desplazamiento significativo de los segmentos óseos.

Impresión:
Enfermedad pulmonar difusa con elementos de fibrosis, con patrón de probable UIP. El vidrio esmerilado de los lóbulos superiores puede corresponder a exacerbación o a infección sobreagregada. Enfisema pulmonar. Leve derrame pleural izquierdo. Ateromatosis aortocoronaria. Fracturas costales izquierdas no desplazadas.